Descripción de hallazgos:
Tráquea y bronquios principales permeables. Han aparecido extenso focos de condensación que comprometen gran parte de los lóbulos inferiores, especialmente a derecha y los segmentos posterior del lóbulo superior derecho y lateral del lóbulo medio. Algunas opacidades en vidrio esmerilado en el lóbulo superior izquierdo. Derrame pleural laminar bilateral. Grandes vasos mediastínicos permeables. Extensas placas ateromatosas en aorta y troncos supraaórticos, de predominio hipodenso y de superficie irregular en la aorta descendente. Corazón aumentado de tamaño, con crecimiento de las cámaras derechas. Ateromatosis coronaria, con signos de revascularización miocárdica. No se observa derrame pericárdico. Linfonodos hiliares bilaterales y subcarinales levemente aumentados de tamaño. Sonda enteral avanzada a abdomen. Esqueleto torácico sin lesiones infiltrativas. Alambres de esternotomía bien alineados.

Impresión:
Hallazgos compatibles con neumonía multifocal. Pequeñas adenopatías hiliares bilaterales y subcarinales. Ateromatosis aortocoronaria, con signos de revascularización miocárdica. Cardiomegalia.